Informe de TC de tórax

Hallazgos:
Árbol traqueo-bronquial principal permeable. Dilatación bronquial a nivel del segmento posterior del lóbulo inferior derecho y bronquiolectasias en segmento superior de la língula, sin cambios. Pulmones sin imágenes de condensación. Nódulos sólidos de 4 mm en segmento posterior del LSD (imagen 97) y de 5 mm en el segmento anterior del LSD (imagen 147), a nivel intercisural a derecha se identifica un nódulo plano de 6 mm, con características de linfonodo pulmonar. Bandas atelectásicas bibasales No se observa derrame pleural significativo. Corazón de tamaño normal. Leve derrame pericárdico. Ateromatosis calcificada de vasos coronarios. Grandes vasos mediastínicos de trayecto y calibre normales. Ateromatosis calcificada aórtica y de vasos supraaórticos. Adenopatias mediastinicas prevasculares, en ventana aorto pulmonar, pretraqueales y linfonodos calcificados en el hilio pulmonar derecho, sin cambios respecto estudio previo. Esqueleto torácico sin lesiones.

Impresión:
Leve derrame pericárdico. Bronquiolectasias en ubicaciones descritas, sin cambios. Adenopatías mediastínicas, sin cambios. Nódulos pulmonares derechos, inespecíficos. Ateromatosis cálcica aórtica, de vasos supraaórticos y coronarias.